Tomografía computada de tórax

Descripción de hallazgos:
Árbol traqueo-bronquial principal permeable. Pulmones adecuadamente insuflados, sin imágenes de condensación ni nódulos sospechosos. Superficies pleurales y pericardio sin alteraciones. Corazón de tamaño normal. Grandes vasos mediastínicos de trayecto y calibre normales. No se observan linfonodos mediastínicos aumentados de tamaño. El timo presenta configuración aproximadamente piramidal, con espesor de 10 mm, y leve reemplazo adiposo (score de Ackman 2). En especial no se observan lesiones nodulares o con densidad pura de partes blandas en el timo. Esqueleto torácico sin lesiones.

Impresión:
Examen sin hallazgos de significado patológico.